TC de tórax

Hallazgos:
Vía aérea principal permeable. Extensos focos de vidrio esmerilado, de predominio peribronquial y en sectores dependientes, más acentuados en el pulmón derecho asociado a engrosamientos septal liso y del intersticio peribroncovascular en forma bilateral. Leve derrame de ambas pleurales bilaterales, de mayor tamaño a derecha. No observo derrame pericárdico. Corazón aumentado de tamaño. Principales vasos mediastínicos de calibre normal. Ateromatosis cálcica aórtica y de ambas arterias coronarias. Adenopatía pretraqueal baja de 11 mm de diámetro. No identifico lesiones óseas destructivas en el esqueleto óseo visualizado.

Impresión:
Los hallazgos en relación al parénquima pulmonar impresionan estar en el contexto de edema pulmonar. Derrame pleural bilateral, levemente más acentuado a la derecha.. Corazón aumentado de tamaño. Ateromatosis aórtica y de ambas arterias coronarias.